Tomografía computada de tórax
Descripción de hallazgos: Árbol traqueo-bronquial principal permeable. Múltiples focos de vidrio esmerilado y algunas condensaciones de distribución periféricas, que comprometen en mayor medida los lóbulos inferiores y escaso vidrio esmerilado en la periferia del lóbulo superior izquierdo. Bandas atelectásicas subsegmentarias en ambos lóbulos superiores e inferiores. No identifico derrame pleural ni neumotórax. Corazón de tamaño normales, sin derrame pericárdico. Grandes vasos mediastínicos de trayecto calibre normal. Ateromatosis cálcica de la aorta. No se identifican linfonodos mayores de 10 mm. No se observan lesiones óseas de aspecto destructivo. Leve aumento de tamaño de la tiroides con contornos nodulares.
Impresión: Neumonía multifocal con patrón sugerente de COVID-19. Bocio tiroideo.